Tomografía computada de tórax

Hallazgos:
Árbol traqueo-bronquial principal permeable. Pulmones adecuadamente insuflados, sin imágenes de condensación. Persisten sin cambios la opacidad nodular subpleural con aspecto de linfonodo intrapulmonar en el LSD (imagen 121) y el nódulo con patrón de calcificación benigno en el segmento superior del LID (imagen 125). No se observa nódulos pulmonares mayores a 4 mm. Superficies pleurales y pericardio sin alteraciones. Corazón de tamaño normal. Grandes vasos mediastínicos de trayecto y calibre normales. No se observan linfonodos mediastínicos aumentados de tamaño. Esófago-entero anastomosis. Esqueleto torácico sin lesiones infiltrativas. Cambios degenerativos de la columna dorsal. Reservorio de quimioterapia en región pectoral derecha, con extremo distal del catéter en vena cava superior.

Impresión diagnóstica:
Examen sin evidencias de diseminación torácica.